Tomografía computada de tórax

Hallazgos:
Vía aérea central permeable, con escasas secreciones en la tráquea y bronquio fuente izquierdo. Traqueostomía. No se observa focos de condensación. Pequeño nódulo de 3 mm en el segmento apicoposterior de lóbulo superior izquierdo (imagen 89) y otro de 2 mm en el mismo segmento (imagen 76). No se observa otros nódulos mayores de 3 mm. Superficies pleurales sin alteraciones. Corazón de tamaño normal. No se observa derrame pericárdico. Leve aumento de calibre de la aorta ascendente, mide 42 mm. Calcificaciones de las arterias coronarias. Placas de ateroma cálcicas en aorta descendente y en el arco aórtico. No se observa adenopatías mediastínicas. Marcapasos en ubicación subcutánea pectoral izquierda, con extremos distales de los electrodos en orejuela derecha y ápice del ventrículo derecho. Fractura compresiva del cuerpo vertebral de L1 con compromiso de la plataforma superior. No se observa lesiones óseas infiltrativas evidentes. Cambios degenerativos multisegmentarios de la columna dorso-lumbar. Nódulo con densidad tejido adiposo supraescapular derecho de 14 mm, posiblemente lipoma. Nódulo paratraqueal alto derecho, impresiona depender del lóbulo tiroideo derecho.

Impresión diagnóstica:
Pequeños nódulos del lóbulo superior izquierdo, de naturaleza indeterminada. Dilatación de aorta ascendente. Ateromatosis aortocoronaria. Fractura compresiva del cuerpo vertebral de L1.